Informe de TC de tórax
Descripción de hallazgos: Tráquea y bronquios principales permeables. Grandes vasos mediastínicos de trayecto y calibre normales. Escasas placas calcificadas aórticas. Corazón de tamaño normal. Leve derrame pericárdico laminar. No se observa linfonodos mediastínicos aumentados de tamaño. No se observan nódulos pulmonares sospechosos. Densidades lineales irregulares de aspecto intersticial en la periferia de ambas bases pulmonares, de aspecto inespecífico y escasos elementos de fibrosis cortical en el segmento basal medial del lóbulo inferior derecho en relación gruesos osteofitos vertebrales. Imagen fusiforme retropectoral izquierda de 28 x 16 mm de diámetro en estrecho contacto con vena axilar ¿adenopatía?
Impresión: Sin hallazgos sugerentes de diseminación pulmonar o mediastínica de su enfermedad de base. Imagen sugerente de adenopatía retropectoral izquierda.